Tomografía computada de tórax
Hallazgos: Vía aérea principal permeable, con algunas secreciones en la tráquea. Engrosamiento bronquial y algunas bronquiectasias cilíndricas y quísticas en el pulmón izquierdo. No se observa focos de condensación ni nódulos pulmonares sospechosos. Atelectasia cicatricial en banda lingular. Patrón en mosaico en el pulmón izquierdo, con disminución del número estructuras vasculares. No se observa derrame pleural. Superficie pleural lisa. Pequeñas hernias diafragmáticas posteriores, con contenido adiposo. Placas de ateroma calcificadas parietales aórticas. Tronco arterial pulmonar de calibre normal. Corazón de tamaño conservado, sin derrame pericárdico. Calcificaciones coronarias. No se observa adenopatías mediastínicas, hiliares ni axilares. Nódulos tiroideos derechos hipodensos de hasta 15 mm. Esqueleto torácico sin lesiones infiltrativas.
Impresión: Bronquiectasias y signos de bronquiolitis constrictiva a izquierda. Ateromatosis aortocoronaria. Nódulos tiroideos.